INFORME DE TC DE TÓRAX

HALLAZGOS:
Artefacto de hipoinsuflación y movimiento. Vía aérea central principal permeable. No se identifican imágenes de condensación ni nódulos pulmonares de aspecto sospechoso mayores de 5 mm. Bandas parenquimatosas bilaterales de aspecto atelectásico, mayor hacia el aspecto posterior de ambos campos pulmonares y hacia las bases. Corazón de tamaño normal. Calcificaciones en vasos coronarios. Grandes vasos mediastínicos de calibre conservado. Finas calcificaciones parietales aórticas y en troncos supraaórticos. Pericardio fino, sin derrame. No se observa derrame pleural. No se observan linfonodos mediastínicos aumentados de tamaño. Esqueleto torácico sin lesiones agresivas evidentes. Nódulo hipodenso tiroideo izquierdo de 8 mm. Sonda enteral cursando por esófago torácico con extremo distal infradiafragmático.

IMPRESIÓN:
Ateromatosis aortocoronaria y de vasos supraaórticos. Nódulo tiroideo izquierdo.